TOMOGRAFÍA COMPUTADA DE TÓRAX
DESCRIPCIÓN DE HALLAZGOS: Árbol tráqueo-bronquial principal permeable. Grandes vasos mediastínicos de trayecto y calibre normal. Placas ateromatosas calcificadas en arco aortico. Pulmones bien insuflados. Foco de condensación que compromete fundamentalmente la língula. En ambos pulmones se identifican pequeñas placas pleurales menores a 20mm, con densidad aproximada de 80UH. No se observa derrame pleural. No se observa linfonodos mediastínicos aumentados de tamaño. Corazón de tamaño normal.
IMPRESIÓN: Foco de condensación lingular, compatible con neumonía. Placas de engrosamiento pleural de carácter inespecífico. Considerar en el diagnostico diferencial exposión a asbesto.